TC de tórax
Descripción de hallazgos: Vía aérea central permeable, con discreto engrosamiento bronquial. Persiste patrón de atenuación en mosaico de perfusión difuso del parénquima. No se observa focos de condensación. Numerosos pequeños nódulos sólidos bilaterales, que no han variado significativamente de tamaño ni en número. Los de mayor tamaño miden 6 mm y se ubican en LM (imagen 189 y 207), en LID (imagen 243) y LII (imagen 261), sin cambios. Finas bandas atelectásicas bilaterales. Quiste aéreo de 15 mm en el LSI. Pequeños granulomas calcificados, sin cambios. Superficies pleurales y pericárdicas sin alteraciones. Corazón de tamaño normal. Relación VD/VI < 1. Calcificaciones coronarias. Tronco de la arteria pulmonar aumentado de calibre, mide 39 mm, sin cambios. A pesar de que no es un estudio dirigido, actualmente no se identifican los defectos de llene en el árbol arterial de lóbulos inferiores descritos en estudio previo. Placas de ateroma parcialmente calcificadas en el arco y aorta descendente. No se observan adenopatías mediastínicas. Pequeña hernia hiatal. No se identifica lesiones óseas destructivas en el esqueleto torácico. Cambios degenerativos multisegmentarios de la columna vertebral. Reservorio de quimioterapia en región pectoral derecha, con extremo distal del catéter en vena cava superior.
Impresión: Estabilidad en tamaño y número de los nódulos pulmonares bilaterales. Dilatación del tronco de la arteria pulmonar y mosaico de perfusión sin cambios, que impresionan en contexto de hipertensión pulmonar crónica. Ateromatosis aortocoronaria.